TC de tórax

Hallazgos:
Tráquea y bronquios visuales permeables. No se observa focos de condensación ni nódulos sospechosos. Superficies pleurales y pericardio sin alteraciones. Corazón de tamaño conservado. Grandes vasos mediastínicos de trayecto y calibre conservados. No se observa linfonodos mediastínicos aumentados de tamaño. Esqueleto torácico sin lesiones infiltrativas evidentes. Alteración morfológica del cuerpo vertebral T4 sin cambios.

Impresión diagnóstica:
Control cáncer de recto, sin evidencias de diseminación torácica